INFORME DE TC DE TÓRAX

DESCRIPCIÓN DE HALLAZGOS:
Árbol tráqueo bronquial principal permeable. No se observan imágenes de condensación ni nódulos sospechosos . Superficies pleurales y pericardio sin alteraciones. Corazón de tamaño normal. Grandes vasos mediastínicos de calibre y trayecto normales. No se observan linfonodos mediastínicos aumentados de tamaño Esqueleto torácico sin evidencias de lesiones traumáticas ni destructivas.

IMPRESIÓN:
Examen sin evidencias de diseminación intratorácica de primario conocido.